Descripción de hallazgos:
Examen técnicamente adecuado, con buena opacificación de la arteria pulmonar y sus ramas. No se observan defectos de llene en el árbol arterial pulmonar compatibles con trombos. Tronco de la arteria pulmonar de 35 mm de diámetro. Cámaras cardiacas aumentadas de tamaño, con relación VD/VI < 1. Grandes vasos mediastínicos sin alteraciones. Leve ateromatosis cálcica a nivel del arco aórtico. Linfonodos subcarinales de hasta 15 mm, inespecíficos. Superficies pleurales y pericardio sin alteraciones. Árbol traqueo-bronquial principal permeable. Engrosamiento difuso de las paredes de bronquios segmentarios y subsegmentarios, asociado a patrón de atenuación en mosaico de predominio en las bases pulmonares. Quiste de 29 mm en el segmento basal del LID. No se observan imágenes de condensación ni nódulos. Esqueleto torácico sin lesiones traumáticas ni infiltrativas. Dos pequeñas lesiones focales hepáticas hipodensas, de aspecto quístico, la mayor de 15 mm en el lóbulo caudado.

Impresión:
Examen sin evidencias de tromboembolismo pulmonar. Engrosamiento de las paredes de bronquios segmentarios y subsegmentarios, asociado a patrón de atenuación en mosaico, hallazgos que pueden estar en el contexto de patología de vía aérea pequeña. Quiste pulmonar en el LID. Cardiomegalia.